Hallazgos: Traquea y bronquios principales de calibre conservado y permeables. Aorta, tronco de arteria pulmonar y vasos supraaórticos de calibre conservado. Corazón de tamaño normal. No se observa derrame pericardico. Parénquima pulmonar de adecuada transparencia, con fenómenos hipoventilatorios bibasales. Atelectasia lineal basal izquierda. No se observa derrame pleural ni neumotórax Fractura del arco posterior de la 9° costilla derecha, sin desplazamiento ni angulación significativos.
Impresión: Fractura del 9° arco costal posterior derecho.